INFORME DE TC DE TÓRAX

HALLAZGOS:
Aorta torácica de calibre y trayecto conservado en todos sus segmentos. Medidas de la aorta: · Anillo valvular aórtico: 27 mm. · Porción sinusal: 35 mm. · Unión sino-tubular: 27 mm. · Aorta ascendente proximal: 30 mm. · Aorta descendente: 23 mm. Calcificación moderada de los velos aorticos. Placas de ateroma calcificadas en el arco aórtico, origen de troncos supraaórticos, anillo valvular aórtico y coronarias. El tronco de la arteria pulmonar mide 26 mm de diámetro. No hay defectos en ramas principales ni intrapulmonares. Corazón levemente aumentado de tamaño. Pericardio sin alteraciones. No se observan linfonodos mediastínicos aumentados de tamaño. Arbol traqueobronquial principal permeable. Pulmones regularmente insuflados. No se observan focos de condensación. Nódulo de 4 mm en el segmento apical del lóbulo superior derecho. Nódulo de 3 mm en el segmento posterior del lóbulo superior derecho. Banda atelectásica en el segmento ápico-posterior del lóbulo superior izquierdo asociado a una tenue opacidad en vidrio esmerilado ovalada de 20 mm de diámetro, probablemente de naturaleza inflamatoria-infecciosa. Superficies pleurales sin alteraciones.

IMPRESIÓN DIAGNÓSTICA:
Examen negativo para tromboembolismo pulmonar. Moderada esclerosis calcificada de la válvula aortica. Nódulos pulmonares en el lóbulo superior derecho, de naturaleza indeterminada. Banda atelectásica asociada a pequeño foco en vidrio esmerilado en el pulmón izquierdo, probablemente de naturaleza inflamatoria-infecciosa.